Informe de TC de tórax
Descripción de hallazgos: Vía aérea principal permeable. Leve a moderado derrame pleural derecho y extenso derrame pleural izquierdo, ambos con densidad de líquido. Atelectasia global del lóbulo inferior izquierdo y de gran parte del lóbulo superior ipsilateral. También hay atelectasia parcial del lóbulo inferior derecho. No se observa neumotórax. Tronco de la arteria pulmonar de calibre normal. Raíz de la aorta aumentada de calibre de hasta 41 mm. Las cámaras cardíacas impresionan de tamaño conservado. Extenso derrame pericárdico con densidad hemática, con un bolsillo de mayor tamaño de hasta 35 mm. Prótesis valvular aórtica. Calcificaciones en arterias coronarias. Linfonodos mediastínicos menores de 10 mm. Leve aumento de la densidad y leve cantidad de líquido del tejido adiposo del mediastino anterior, de aspecto postquirúrgico. Alambres de esternotomía contínuos, bien alineados y cambios de aspecto postquirúrgicos en pared torácica a nivel de la línea media. Electrodos epicárdicos. Esqueleto torácico sin lesiones destructivas.
Impresión: Hemopericardio severo. Derrame pleural severo izquierdo y moderado a derecha. Atelectasia lobar inferior izquierda y atelectasia parcial del lóbulo inferior derecho y lóbulo superior izquierdo. Ateromatosis cálcica aorto-coronaria. Dilatación de aorta ascendente.